Tomografía computada de tórax

Descripción de hallazgos:
Válvula aórtica tricúspide, con planimetría de apertura de 0,95 cm², velos engrosados y esclerosis valvular con score de calcio medido en 2743 UA. No se observa calcificación del anillo. Aterosclerosis aórtica, de arterias ilíacas y femorales con placas de ateroma complejas, de contornos irregulares y algunas de ellas ulceradas. Flap de disección de 4 cm de longitud en aorta infrarrenal con el lumen falso permeable. Estenosis de arteria ilíaca común izquierda con un diámetro mínimo de 5 mm. Las medidas de la aorta son las siguientes: Anillo valvular: 28 x 20mm (perímetro: 78 mm., área: 448 mm²). Senos de Valsalva: 30 x 30 x 32 mm. Unión sinotubular: 28 mm. Ascendente: 32 mm. Cayado: 24 mm. Descendente: 27 mm (grado de calcificación 1). Descendente distal: 24 mm (grado de calcificación 1). Suprarrenal: 20 mm (grado 1). Infrarrenal: 7 mm (lumen verdadero) Suprarrenal: 20 mm (grado calcificación 1). Infrarrenal: 8 mm Flap de disección (grado en calcificación 2). Ilíaca común derecha: 8 mm. Ilíaca común izquierda: 5 mm. Ilíaca externa derecha: 6,6 mm. Ilíaca externa izquierda: 4 mm. Femoral derecha: 6 mm. (Calcificación posterior) Femoral izquierda: 5 mm Subclavia derecha: 8 mm. Subclavia izquierda: 5 mm. Emergencia alta de arterias coronarias de de unión sino tubular, con distancia del tronco coronario izquierdo de 17 mm desde el anillo y de la arteria CD de 16 mm. Troncos abdominales permeables. Hígado sin lesiones focales. Vesícula, vía biliar normal. Páncreas, bazo y glándulas suprarrenales normales. Riñones bien situado, forma y tamaño normal, bien perfundido. En el tubo digestivo no se observan engrosamientos parietales o dilatación.

Impresión diagnóstica:
Importante esclerosis valvular aórtica. Ateromatosis toracoabdominal con placas complejas. Estenosis de arteria ilíaca común izquierda.